INFORME DE TC DE TÓRAX
HALLAZGOS: Tráquea y bronquios principales permeables. Leve dilatación bronquial cilíndrica en las regiones basales. No se observa foco de condensación. En segmento basal posterior del LID, persiste nódulo subpleural en segmento basal posterior del LID, de 5mm (Imagen 156) y se observan dos imágenes nodulares más pequeñas que impresionan confluir (Imagen 167). Ha desaparecido la imagen nodular subpleural del LII presente en estudio previo. Nódulo con atenuación en vidrio esmerilado en el lóbulo medio de 6 mm, sin cambios Imágenes lineares irregulares subpleurales, en algunas zonas dependientes. Superficie pleural y pericárdica sin alteraciones. Grandes vasos mediastínicos de calibre y trayecto normal. Corazón de tamaño normal. Linfonodos mediastínicos e hiliares levemente aumentados de tamaño, sin variaciones. Linfonodos axilares prominentes. No se observan lesiones óseas infiltrativas ni traumáticas evidentes. Cambios degenerativos en columna dorsal. Nódulo tiroideo hipodenso derecho de 11mm.
IMPRESIÓN: Pequeño nódulo subsólido persistente en el lóbulo medio. Opacidades nodulares subpleurales sin cambios significativos. Pequeñas bronquiectasias cilíndricas basales. Linfonodos mediastínicos e hiliares derechos levemente aumentados de tamaño, inespecíficos. Se sugiere controlar.